Hallazgos: Tráquea y vía aérea central permeable, con algunas imágenes nodulares en bronquio fuente derecho, posiblemente secreciones. La condensación en el segmento anterior del lóbulo superior derecho ha disminuido de tamaño, mide 26 mm (antes 32 mm) y ya no se observa cavitación. Disminución de tamaño de los múltiples focos de consolidación de distribución en parche en ambos campos pulmonares. Derrame pleural bilateral, moderado a derecha y leve a izquierda, este último de menor cuantía respecto a examen previo. Engrosamiento septal bilateral sin variaciones. Linfonodos paratraqueales superiores e inferiores bilaterales, subcarinales e hiliares aumentados de tamaño, sin cambios significativos. Corazón de tamaño normal. Grandes vasos mediastínicos de calibre conservado. Derrame pericárdico leve, sin cambios. Placas ateromatosas calcificadas coronarias. Lesiones óseas líticas y escleróticas difusas en esqueleto axial, sin cambios. Catéter pigtail en pelvis renal derecha.
Impresión diagnóstica: Control de neumonía necrotizante de lóbulo superior derecho, que ha disminuido de tamaño y que ya no presenta cavitación. Disminución de condensaciones multifocales. Derrame pleural bilateral, con leve disminución a izquierda. Derrame pericárdico sin cambios significativos. Múltiples lesiones osteolíticas y escleróticas de esqueleto axial sin cambios.